HALLAZGOS: Tráquea permeable. Bronquiolectasias aisladas en el pulmón derecho. Opacidades en banda perihiliares bilaterales de aspecto residual. En el presente control ya no son evidentes los nódulos pulmonares de distribución al azar descritos en examen previo, sólo persiste un pequeño nódulo de 5 mm en el segmento basal lateral del lóbulo inferior derecho (imagen 210). No se observa derrame pleural. Corazón de tamaño normal. No se identifica derrame pericárdico. Grandes vasos mediastínicos de trayecto y calibre normal. Reservorio de quimioterapia en hemitórax izquierdo con catéter cuyo extremo se encuentra en vena cava superior. Importante disminución de tamaño de la masa mediastínica anterior, actualmente corresponder a un tejido con densidad de partes blandas que se extiende desde el nivel de la vena innominada hacia caudal, contactando el pericardio, sin efecto de masa ni invasión de estructuras adyacentes, mide 11.5 x 6,8 x 2.1 cm aproximadamente (medía 19 x 16 x 8 cm). Linfonodos mediastínicos de tamaño normal. Ya no son evidentes las adenopatías paracardiacas. No se observa adenopatías hiliares ni axilares. No se observa lesión infiltrativa en el esqueleto torácico.
IMPRESIÓN DIAGNÓSTICA: Importante disminución de tamaño de la masa mediastínica anterior y regresión de los nódulos pulmonares, las adenopatías paracardiacas y el derrame pleural derecho. Pequeño nódulo del lóbulo inferior derecho de naturaleza indeterminada.